Informe de TC de tórax

Hallazgos:
Examen técnicamente adecuado, con buena opacificación de la arteria pulmonar y sus ramas. No se observan defectos de llene en el árbol arterial pulmonar compatibles con trombos. El tronco de la arteria pulmonar mide 29 mm de diámetro. Corazón aumentado de tamaño a expensas de crecimiento auricular izquierdo, con adecuada relación VD/VI < 1. Pericardio sin alteraciones. Grandes vasos mediastínicos sin alteraciones. Placas marginales calcificadas aórticas y de vasos supraaórticos. Adenopatía paratraqueal inferior izquierda de 11 mm. Linfonodos mediastínicos prominentes. Leve derrame pleural bilateral, mayor a derecha. Vía aérea principal permeable, con engrosamiento bronquial difuso bilateral. Opacidades parenquimatosas en vidrio esmerilado bilaterales, de distribución parchada, peribroncovasculares, asociadas a engrosamiento septal liso difuso, de predominio apical. Condensación - atelectasia subsegmentaria basal derecha. No se observan lesiones óseas de aspecto agresivo.

Impresión diagnóstica:
Examen sin evidencias de tromboembolismo pulmonar. Signos de edema pulmonar agudo asociado a cardiomegalia y derrame pleural bilateral leve, mayor a derecha. Condensación - atelectasia subsegmentaria basal derecha. Linfonodos mediastínicos prominentes y adenopatía paratraqueal inferior izquierda, inespecíficos. Ateromatosis calcificada aórtica y de vasos supraaórticos.